Tomografía computada de tórax

Hallazgos:
Vía aérea principal permeable. No se observa focos de condensación ni nódulos pulmonares sospechosos. Banda atelectásica el segmento posterior del lóbulo superior derecho. Adyacente a ésta se observa algunas pequeñas imágenes nodulares hipodensas, con aspecto de impactaciones mucosas. Tenues opacidades en vidrio esmerilado peribroncovasculares y periféricas en el lóbulo superior derecho. Bandas atelectásicas bibasales. No se observa derrame pleural ni pericárdico. Grandes vasos mediastínicos permeables y de calibre conservado, con algunas placas de ateroma parcialmente calcificadas parietales aórticas. Corazón de tamaño normal. Calcificación del anillo mitral y de la raíz aórtica. Calcificaciones coronarias. No se observa adenopatías mediastínicas, hiliares ni axilares. Esqueleto torácico sin lesiones destructivas.

Impresión:
Opacidades pulmonares de aspecto inflamatorio en el lóbulo superior derecho. Ateromatosis aortocoronaria.